Hallazgos: Árbol traqueo bronquial principal permeable. No se observan imágenes de condensación. Persisten nódulos pulmonares de menos de 4 mm del segmento superior del lóbulo inferior derecho y basal lateral del izquierdo, sin cambios significativos con respecto a examen previo. Los nódulos en vidrio esmerilado descritos en exámenes previos se observan estables a nivel de ambos lóbulos inferiores. No se observa derrame pleural. Vasos mediastínico de calibre normal. La aorta ascendente mide 26 mm y el tronco de la arteria pulmonar 20 mm. Corazón de tamaño normal. No se observan linfonodos mediastínicos mayores de 10 mm. Glándula tiroides aumentada de tamaño, de aspecto heterogéneo, con múltiples nódulos hipodensos, el mayor de ellos de 15 mm en el lóbulo izquierdo, sin cambios significativos con respecto a examen previo. Reservorio de quimioterapia en la pared torácica anterior izquierda, con catéter venoso subclavio con extremo distal en vena cava superior. Esqueleto óseo torácico sin lesiones.
Impresión: Control de cáncer de ovario, con nódulos pulmonares bilaterales de aspecto inespecífico, sin cambios con respecto a examen previo. Bocio multinodular, estable.